TC DE TÓRAX

HALLAZGOS:
Tráquea y bronquios principales permeables. En el segmento apicoposterior del lóbulo superior izquierdo se identifica un nódulo sólido con broncograma aéreo de 7 mm (imagen 33). Dos nódulos de 3 mm en segmento anterior del lóbulo superior y en segmento superior del lóbulo inferior a derecha. Escasas opacidades de aspecto residual en ambos ápices pulmonares. Áreas aisladas de enfisema pulmonar centrolobulillar. No se visualiza condensación pulmonar. Superficies pleurales normales. Corazón de tamaño normal. Pericardio sin alteraciones. Grandes vasos mediastínicos de calibre normal. El tronco de la arteria pulmonar mide 22 mm. Linfonodos mediastínicos de tamaño normal. No se observa lesiones óseas destructivas.

IMPRESIÓN DIAGNÓSTICA:
Nódulo pulmonar izquierdo de aspecto sospechoso. Pequeños nódulos pulmonares derechos de naturaleza indeterminada. Enfisema pulmonar.